INFORME DE TC DE TÓRAX
HALLAZGOS: Árbol traqueo-bronquial principal permeable. No se observan imágenes de condensación. Los nódulos pulmonares sólidos bilaterales han disminuido de tamaño. Los de mayor tamaño se ubican en el segmento superior de LII (imagen 116) el cual actualmente mide 14 mm (previo 17 mm) y en el segmento basal posterior de LID (imagen 206) que mide actualmente 7 mm (previo 17 mm). No se observa derrame pleural ni pericárdico. Corazón de tamaño normal. Grandes vasos mediastínicos de calibre y trayecto normal. Ateromatosis aórtica y de arterias coronarias. Disminución del tamaño adenopatías hiliares derechas, actualmente la de mayor tamaño mide 19 mm en el eje menor y de las de las adenopatías paratraqueal inferior derecha y subcarinal. No se observan adenopatías hiliares izquierdas. No se observa lesiones óseas traumáticas ni destructivas. Material de osteosíntesis en columna cervical inferior. Pequeñas imágenes osteoblásticas en escápula derecha y en apófisis transversa izquierda de T9, con aspecto de foco de enostosis.
IMPRESIÓN DIAGNÓSTICA: Nódulos pulmonares bilaterales, adenopatías hiliares y mediastínicas, de menor tamaño que en estudio previo. Ateromatosis aórtica y coronaria.